Informe de TC de tórax
Hallazgos: Árbol tráqueo-bronquial principal permeable. Grandes vasos mediastínicos de trayecto y calibre normal. Pulmones bien insuflados, sin imágenes de condensación ni nódulos. No se observa derrame pleural. Adenopatía yugular izquierda, de 10 mm de diámetro menor. Adenopatia mamaria interna izquierda de 6 mm. Corazón de tamaño normal.
Impresión: Adenopatias cervical inferior y mamaria interna izquierdas.